Informe de TC de tórax
Descripción de hallazgos: Árbol traqueo bronquial principal permeable. No se observan imágenes de condensación. Opacidad nodular en el segmento basal posterior del LII de 15 mm, sin cambios respecto a estudio previo (imagen 105). Nódulo del segmento basal lateral del LII sin cambios significativos de tamaño, actualmente mide 4 mm (imagen 94). Superficies pleurales y pericardio sin alteraciones. Corazón de tamaño normal. Grandes vasos mediastínicos de calibre y trayecto conservado. No se observan linfonodos mediastínicos aumentados de tamaño. Esqueleto torácico sin lesiones destructivas. Pequeño foco de enostosis en cabeza humeral derecha, sin cambios.
Impresión: Examen sin cambios significativos respecto a estudio previo.